TOMOGRAFÍA COMPUTADA DE TÓRAX
DESCRIPCIÓN DE HALLAZGOS: Árbol traqueo-bronquial principal permeable. Pulmones adecuadamente insuflados, sin imágenes de condensación. Atelectasias lineales basales izquierdas. Nódulo en segmento basal posterior del LII (imagen 255) que mide 6,4 mm. Otro nódulo cisural (imagen 269) de 4,5 mm. Superficies pleurales y pericardio sin alteraciones. Corazón de tamaño normal. Ateromatosis de arterias coronarias. Grandes vasos mediastínicos de trayecto y calibre normales. Ateromatosis aortica No se observan linfonodos mediastínicos aumentados de tamaño. Esqueleto torácico sin lesiones traumáticas ni infiltrativas evidentes. Espondilosis dorsal.
IMPRESIÓN DIAGNÓSTICA: Pequeño nódulo pulmonar izquierdo sin cambios respecto a estudio previo.